TC DE TÓRAX

HALLAZGOS:
Tráquea y bronquios de calibre normal. Tubo endotraqueal en buena ubicación. Secreciones traqueobronquiales. Se han agregado cavitaciones y pequeños abscesos de hasta 17 mm en el espesor del de condensación del lóbulo medio. Se han agregado además pequeñas áreas hipodensas en el espesor de condensaciones del lóbulo inferior derecho. Gruesas bandas pleuroparenquimatosas en lóbulo superior derecho asociado a múltiples nódulos pulmonares, algunos calcificados, sin variación. Resolución del foco de condensación nodular superior derecho, persistiendo área en vidrio esmerilado y leve retracción cisural en la actualidad. Persisten focos condensantes y áreas parcheadas ni esmerilado peribroncovascular en lóbulo inferior derecho de aspecto aspirativo. Se ha agregado a atelectasia subsegmentaria basal posterior del lóbulo inferior izquierdo. Leve derrame pleural bilateral, de leve mayor cuantía respecto al control previo. No se han agregado otros focos de condensación. Corazón de tamaño normal. No se ha agregado derrame pericárdico. Calcificaciones en arterias coronarias. Arteria pulmonar de calibre conservado. Aorta calibre normal, con placas de ateroma calcificadas en las paredes. Tronco vasculares supraaórticos de calibre normales. Catéter venoso yugular derecho con extremo distal en vena cava superior. Sonda al interior del esófago. No se han agregado lesiones óseas destructivas.

IMPRESIÓN DIAGNÓSTICA:
Se han agregado áreas de necrosis y pequeños abscesos pulmonares en focos condensantes de lóbulo medio y lóbulo inferior derecho. Resolución parcial del foco condensante en lóbulo superior derecho. Bandas pleuroparenquimatosas y nódulos pulmonares sin cambios. Leve derrame pleural bilateral, de leve mayor cuantía. Resto sin variación.